TC DE TÓRAX

DESCRIPCIÓN DE HALLAZGOS:
Derrame pleural izquierdo, con componente intracisural, asociado a condensación atelectásica de los segmentos basal posterior y antero-medial del lóbulo inferior de ese lado. También hay un leve derrame pleural derecho con atelectasia subsegmentarias basales posteriores. Engrosamiento de la cisura mayor derecha. Tráquea y bronquios principales permeables. No se observan nódulos en el parénquima pulmonar. Embolos de cemento en circulación pulmonar sin cambios. Grandes vasos mediastínicos permeables, de calibre normal. Ateromatosis cálcica aórtica. Material de cemento en la vena ácigos. Corazón de tamaño conservado, con escaso contenido líquido en el espacio pericárdico. No se observa el contenido denso descrito previamente en el ventrículo derecho. Cambios postquirúrgicos antiguos en esqueleto dorsolumbar, caracterizado por material de cemento y artrodesis. Suturas metálicas esternales.

IMPRESIÓN:
Embolos de cemento en la circulación pulmonar. Moderado derrame pleural izquierdo y leve a derecha, con atelectasia de segmentos posteriores de ambos lóbulos inferiores, mayormente a izquierda. Mínimo derrame pericárdico.